Hallazgos: Examen técnicamente adecuado, con buena opacificación de la arteria pulmonar y sus ramas. No se identifican defectos de llene en el árbol arterial pulmonar que sean compatibles con trombos. El tronco de la arteria pulmonar mide 29 mm de diámetro. Corazón de tamaño normal, con relación VD/VI <1. No se observa derrame pericárdico. Calcificaciones coronarias y en la aorta. Catéter venoso yugular derecho con extremo distal en vena cava superior. Adenopatías hiliares bilaterales de hasta 11 mm. No se observa derrame pleural. Tráquea y bronquios principales permeables. Focos de condensación en segmentos posterior del lóbulo superior derecho, lateral del lóbulo medio, superiores y basales posteriores, laterales y mediales de los lóbulos inferiores. Tenues opacidades en vidrio esmerilado en el segmento posterior del lóbulo superior derecho. Quiste aéreo subpleural de pared fina de 17 mm en el lóbulo medio. Hernia hiatal por deslizamiento. Fractura por aplastamiento con esclerosis del cuerpo vertebral de T12, con leve pérdida del alineamiento del muro posterior vertebral. Secuelas de fracturas costales anteriores bilaterales.
Impresión: Examen sin evidencias de tromboembolismo pulmonar. Focos de condensación bilaterales, compatibles con neumonía multifocal. Adenopatías hiliares. Ateromatosis aortocoronaria. Hernia hiatal. Fractura por aplastamiento del cuerpo vertebral de T12.